TOMOGRAFÍA COMPUTADA DE TÓRAX
HALLAZGOS: Tráquea, vía aérea central permeable. No observo focos de consolidación. No se observo derrame pleural ni neumotórax. En mediastino no adenopatías, timo de tamaño normal para la edad. Aorta y vértebra pulmonar de calibre conservado.
IMPRESIÓN DIAGNÓSTICA: Estudio sin hallazgos de significado patológico. No observo adenopatías axilares ni supra claviculares.